Informe de TC de tórax

Hallazgos:
Se logra adecuado contraste a nivel de arteria pulmonar y ramas segmentarias, no observando defectos de llene sugerentes de trombos. Arteria pulmonar aumentada de calibre mide hasta 46 mm a nivel de la bifurcación. La aorta ascendente mide 38 mm y la descendente mide 27 mm. Venas pulmonares axiales prominentes. Corazón aumentado de tamaño, a expensas de cámaras izquierdas, mayor en aurícula, sin desviación del septo. Leve derramen pericárdico. Se identifica en el arco aortico, distal a la emergencia de la arteria subclavia izquierda un ductus persistente de forma tubular, que mide 5 mm de longitud y 6 mm de diámetro, con su extremo aórtico de 7 x 5 mm y extremo pulmonar de 6 x 5 mm. En el extremo aortico presenta una dilatación aneurismática de 20 mm de diámetro con calcificación anular parietal. Se aprecia jet de medio de contraste desde aorta a arteria pulmonar. Calcificación parietal en arco aortico y arterias coronarias. Árbol tráqueo-bronquial principal permeable. Pulmones regularmente insuflados, presenta patron de atenuación en mosaico. Bandas atelectasias bibasales Nódulo sólido en segmento posterior del LII que mide 7 mm y otro de similares caracteristicas en el segmento basal lateral de este lóbulo. No se observa derrame pleural. No se observa linfonodos mediastínicos aumentados de tamaño. Nódulo calcificado en lóbulo tiroideo derecho.

Impresión:
Ductus persistente, asociado a leve dilatación aneurismática del extremo aortico. Signos de hipertensión pulmonar Patrón en mosaico, que puede estar en contexto de patología de base. Nódulos pulmonares, de naturaleza indeterminada. Cardiomegalia Derrame pericardico leve